Hallazgos:
Tráquea y bronquios principales permeables. Evaluación del parénquima pulmonar limitada por artefacto de movimiento respiratorio . Hay un nódulo de 4 mm en el segmento lateral del lóbulo medio, que no se reconoce en el estudio previo en la que este segmento se encontraba colapsado (atelectasia). Atelectasia pasiva de ambos lóbulos inferiores. Derrame pleural bilateral de leve cuantía. Nódulo subpleural de 3 mm basal ántero-medial del lóbulo inferior izquierdo. Adenopatías mediastínicas. Aorta y arteria pulmonar de calibre normal. Mínimo derrame pericárdico laminar. Corazón de tamaño normal, aorta y arteria pulmonar permeables. No se demostró masas ni adenopatías mediastínicas. Traqueostomía bien posicionada. Hay un defecto de llene bien delimitado en la vena yugular interna derecha. Vía venosa central izquierda con extremo distal del tronco venoso.

Impresión:
Derrame pleural bilateral, con pequeños nódulos pulmonares de aspecto indeterminado. Derrame pericárdico. Trombosis de la vena yugular interna derecha.